TC de tórax

Descripción de hallazgos:
Árbol tráqueo-bronquial principal permeable, con marcado engrosamiento de paredes bronquiales, múltiples bronquiectasias cilíndricas, varicosas y quísticas bilaterales, con áreas de impactacion mucosa en la vía aérea distal, predominantemente del lóbulo inferior izquierdo. Atelectasias subsegmentarias de aspecto cicatricial que predominan en el segmento posterior del LSD, apicoposterior y basal antero medial izquierdos. Grandes vasos mediastínicos de trayecto y calibre normales. El tronco de la arteria pulmonar mide 21mm. Placas aorticas y coronarias calcificadas. Pulmones moderadamente insuflados, con patrón de atenuación en mosaico bilateral y opacidades nodulares centrolobulillares bilaterales con morfología de árbol en brote, lo que pudiera traducir impactacion mucosa de la vía aérea distal o signos de bronquiolitis infecciosa. No se observa derrame pleural. No se observa linfonodos mediastínicos aumentados de tamaño. Corazón de tamaño normal. Nódulo tiroideo izquierdo hipodenso de 8mm. Incidentalmente se observa una imagen hepática hipodensa de 24mm., que muestra realce nodular, periférico y discontinuo, que progresa lentamente en forma centrípeta; un aneurisma parcialmente calcificado de 5mm en la arteria esplénica y una lesión focal renal izquierda con densidad de tejido adiposo de 11mm.

Impresión:
Bronquiectasias y atelectasias subsegmentarias bilaterales de aspecto cicatricial. Nódulos centrolobulillares bilaterales y patrón de atenuación en mosaico, compatibles con signos de bronquiolitis obliterante. Ateromatosis aorto-coronaria.